TC DE TÓRAX

HALLAZGOS:
Árbol traqueo-bronquial principal permeable. No se observa imágenes, ni nódulos evidentes. Superficies pleurales sin alteraciones, sin derrame Pericardio fino. Corazón con aumento de tamaño las cavidades izquierdas. Prótesis valvular aortica Grandes vasos mediastínicos de trayecto conservados. Tronco de la arteria pulmonar mide 23 mm de diámetro. Aorta ascendente mide 50 mm en el mismo plano, aorta descendente mide 38 mm. Ateromatosis cálcica aortica, que se distribuye principalmente en el cayado y aorta descendente. Se observan placas de calcio en la región proximal de la porción tubular y otros ubicadas hacía medial y posterior en el resto de esta porción. No se observan linfonodos mediastínicos aumentados de tamaño. Esqueleto torácico sin lesiones traumáticas ni infiltrativas. Alambres de estereotomías en la línea media.

IMPRESIÓN:
Dilatación aneurismática de la aorta tóracica. Ateromatosis cálcica aortica.